Hallazgos: Árbol tráqueo bronquial principal permeable. Grandes vasos mediastínicos de calibre y trayecto conservado. Todas las arterias visibles son permeables, de calibre conservado, sin áreas de estenosis ni dilataciones. No se observan engrosamientos parietales. Pulmones adecuadamente insuflados sin imágenes de condensación ni nódulos mayores a 3 mm. Atelectasia subsegmentaria basal izquierda. No se observan linfonodos mediastínicos aumentados de tamaño. No se observa derrame pleural ni neumotórax. Corazón de tamaño normal. No se observa derrame pericárdico.
Impresión: Examen sin signos de compromisos de arterias torácicas.